TC de tórax
Hallazgos: Árbol traqueo-bronquial principal permeable. No se observa imagen de condensación. Opacidades lineales de aspecto residual postquirúrgico en el segmento anterior del lóbulo superior izquierdo y língula y elementos de sutura en pared torácica anterosuperior izquierda. Opacidad nodular de 6 mm adosada a una estructura vascular y de morfología poligonal en el segmento basal lateral del lóbulo inferior izquierdo, sin cambios respecto a estudio previo y que puede corresponder a un linfonodo intrapulmonar. Superficies pleurales y pericardio sin alteraciones. Grandes vasos mediastínicos de calibre y trayecto normales. Corazón de tamaño normal. No se observan linfonodos mediastínicos ni hiliares aumentados de tamaño. No se identifican lesiones óseas infiltrativas en esqueleto torácico. Cambios degenerativos de columna dorsal.
Impresión: Cambios postquirúrgicos en lóbulo superior y pared torácica izquierdos. Resto del estudio sin nuevos hallazgos relevantes.